INFORME DE TC DE TÓRAX

HALLAZGOS:
Vía aérea principal permeable. Leve engrosamiento bronquial. En el lóbulo superior izquierdo se identifica una lesión cavitada de 30 mm, de bordes espiculados, retracción del parénquima adyacente, comunicada con el árbol bronquial, presenta contenido hipodenso nodular y gas. Se asocia a opacidades nodulares centrolobulillares sólidas y en vidrio esmerilado en el LSI y en el segmento superior del LII, algunas con morfología de "árbol en brote". Bronquiectasias cilíndricas y atelectasias subsegmentarias en el LSI y en el segmento superior del LII. No se observa derrame pleural ni pericárdico. Corazón de tamaño normal. Ateromatosis cálcica de vasos coronarios. Grandes vasos mediastínicos de tamaño normal. El tronco de la arteria pulmonar mide 26 mm. Ateromatosis aórtica y de vasos supraaórticos, con placa ulcerada en arteria subclavia izquierda. No se aprecia linfonodos mediastínicos mayores de 10 mm. No se observa lesiones óseas destructivas. Fractura antigua del tercio medio de la clavícula izquierda. Hígado con prominencia cisural e hipertrofia relativa del caudado. Esplénulos (2) de hasta 13 mm como variante anatómica.

IMPRESIÓN DIAGNÓSTICA:
Los hallazgos descritos son compatibles con TBC activa en LSI y segmento superior del LII. Ateromatosis aortocoronaria y de vasos supraaórticos. Signos de daño hepático crónico.